TC de tórax
Descripción de hallazgos: Árbol traqueo-bronquial principal permeable. Pulmones adecuadamente insuflados, no se observan focos de condensación. Nódulo alargado de 4 mm en LID (img 82). Dos nódulos adosados a la pleura en segmento basal lateral LID de 5mm (img 110 y 127). Superficies pleurales y pericardio sin alteraciones. Corazón de tamaño normal. Grandes vasos mediastínicos de trayecto y calibre normales. Calcificaciones parietales de aorta torácica y troncos supra-aórticos. No se observan linfonodos mediastínicos aumentados de tamaño. Esqueleto torácico sin lesiones destructivas.
Impresión: Nódulos pulmonares de naturaleza indeterminada.